Informe de TC de tórax
Hallazgos: Tubo traqueal bien posicionado. La tráquea distal y bronquios principales son de limitada valoración por adquisición en espiración, aparecen permeables. Pulmones poco insuflados, presentan un patrón difuso de relleno alveolar asociado a engrosamiento de los septos, que compromete ambos campos con predominio en lóbulos superiores, condensación completa con disminución de volumen y broncograma aéreo de ambos lóbulos inferiores. Derrame pleural bibasal de moderada cuantía. Corazón aumentado de tamaño, crecimiento de cavidades derechas. Arteria pulmonar dilatada, de 33 mm. Aorta torácica de calibre conservado. Vía venosa en ambas venas yugulares con extremo en aurícula derecha. Sonda enteral 2) con extremo a nivel abdominal.
Impresión diagnóstica: Patrón de relleno alveolar difuso con mayor compromiso de lóbulos inferiores, compatible con diagnóstico de referencia de distress. Signos de hipertensión pulmonar, dilatación de cavidades derechas. Derrame pleural bilateral de moderada cuantía.